Informe de TC de tórax
Hallazgos: Vía aérea central permeable, con secreciones en la tráquea y bronquios fuente. la tráquea presenta morfología aplanada, con disminución del diámetro transverso, siendo el valor mínimo de aproximadamente 6 mm a nivel superior. Engrosamiento bronquial difuso. Múltiples bronquiectasias quísticas centrales y periféricas de diversos tamaños, ubicados predominantemente en lóbulos inferiores y lóbulo medio. En este control no presentan niveles líquidos ni cambios inflamatorios. Parénquima pulmonar con patrón de atenuación en mosaico de perfusión bilateral, especialmente del pulmón derecho, con áreas de atrapamiento aéreo en espiración. No se observa signos de enfermedad intersticial. Pequeños nódulos centrolobulillares bilaterales, ubicados predominantemente en el segmento posterior del lóbulo superior derecho. Nódulos pulmonares sólidos derechos, el mayor de ellos de 14 mm ubicado en el segmento basal posterior del lóbulo inferior derecho (imagen 278). El tronco arterial pulmonar mide 30 mm de diámetro. Restantes grandes vasos mediastínicos de calibre y trayecto conservados. Corazón de tamaño normal. Ateromatosis calcificada de vasos coronarios. No se observa derrame pericárdico. No se identifica adenopatías mediastínicas. Linfonodos hiliares calcificados. En los cuerpos vertebrales de T8 y T12, se identifica lesiones focales de bordes escleróticos bien definidos, con trabeculado en su interior, compatible con hemangiomas. No se identifican lesiones de aspecto agresivo. Hernia hiatal por deslizamiento. Colelitiasis. Aerobilia.
Impresión: Bronquiectasias quísticas bilaterales y signos de bronquiolitis constrictiva. Nódulos pulmonares derechos, de naturaleza indeterminada. Ateromatosis cálcica coronaria. Hernia hiatal. Colelitiasis.